Informe de TC de tórax

Hallazgos:
El nódulo de 5 mm ubicado en el lóbulo medio y el pequeño nódulo de 3 mm del lóbulo inferior izquierdo no presentan variaciones de morfología ni tamaño. No han aparecido otros nódulos. Opacidades de aspecto cicatricial en el lóbulo inferior derecho, sin variaciones. Calcificación pleural izquierda, sin significado patológico actual. Grandes vasos de configuración y calibre conservado. Ateromatosis aórtica. Corazón de tamaño normal. No se observan linfonodos hiliares o mediastínicos aumentados de tamaño.

Impresión diagnóstica:
Examen sin cambios al comparar con estudio previo de Octubre del 2010.